Informe de TC de tórax

Antecedentes:
Shock séptico y hemorrágico. Empiema pleural drenado puntos se compara con tomografía de 3 de mayo.

Hallazgos:
Tubo traqueal bien situado. Persiste la extensa condensación y vidrio esmerilado en el lóbulo superior derecho, que no capta contraste y con pequeñas imágenes vasculares periféricas que sugiere un sangramiento pulmonar. El derrame pleural derecho leve no ha variado significativamente su cuantía. Presenta áreas más densas en su espesor compatibles con contenido hemático. Engrosamiento de las hojas pleurales. Persiste la atelectasia del lóbulo medio y lóbulo inferior sin cambios significativos en los controles. Los tubos de drenaje no han cambiado posición. No han aparecido otras alteraciones en el parénquima o la pleura. Corazón y grandes vasos sin variaciones. No se observan defectos de llene en el territorio vascular pulmonar. Linfonodos mediastínicos sin cambios. Suturas metálicas esternales. Moderada ascitis.

Impresión:
Leve derrame pleural derecho con componente hemático. Extensa condensación en el lóbulo superior derecho sospechoso de un hematoma intraparenquimatoso, sin cambios significativos. Atelectasia de lóbulo medio y lóbulo inferior derecho sin cambios. Resto del estudio sin variaciones.